TC de tórax

Descripción de hallazgos:
Se obtiene contraste adecuado de la arteria pulmonar. El tronco de la arteria pulmonar se observa de calibre normal. No se observa defecto de llene sugerente de trombo. Relación VD/VI menor a 1. Foco de condensancion periferico en el lobulo superior derecho. En el parenquima adyacente se observa densidades centrolobulillares, algunos con configuracion en “arbol en brote”. Imágenes similares se observan en el segmento superior del lobulo inferior derecho. No se observa derrame pleural.